HALLAZGOS:
Árbol traqueobronquial principal permeable. Pulmones adecuadamente insuflados, sin imágenes de condensación. Dos pequeños granulomas calcificados en el lóbulo superior izquierdo. Superficies pleurales y pericardio sin alteraciones. Corazón de tamaño normal. Grandes vasos mediastínicos de trayecto y calibre normales. Adenopatías paracardíacas de hasta 8 mm en el eje menor. Espondilosis dorsal. Lesiones focales hepáticas y lesión focal esplénica.

IMPRESIÓN DIAGNÓSTICA:
Adenopatías paracardíacas.